TC de tórax

Hallazgos:
Árbol traqueobronquial permeable. Linfonodos prevasculares y pretraqueales aumentados en número, menores a 10 mm. Cavidades cardíacas de adecuado tamaño. Moderado derrame pericardico. Aorta de trayecto y calibre habitual. Tronco de la arteria pulmonar mide 23 mm. No se observan masas ni nódulos pulmonares. Atelectasias lineales bibasales. Escaso enfisema paraseptal en el ápice derecho. Elevación del hemidiafragma derecho secundario a ascitis. Sonda enteral.

Impresión:
Linfonodos mediastínicos aumentados de número. Pequeñas bandas atelectásicas bibasales. Moderado derrame pericardico.